Tomografía computada de tórax
Hallazgos: Artefacto de movimiento respiratorio, que degrada la calidad de la imagen. Adecuado contraste de arteria pulmonar y ramas principales. No se observa defectos de llene sugerentes de trombos. El tronco de la arteria pulmonar es de calibre normal. Corazón de tamaño conservado, con relación VD-VI menor a 1. Aorta torácica permeable y de calibre normal. Dilatación de venas ácigos y hemiácigos, asociado a desarrollo de marcada circulación colateral de tipo venoso de la pared tóraco abdominal bilateral. Linfonodos mediastínicos de tamaño normal. Vía aérea principal permeable. No se observa imágenes de condensación. Fenómenos atelectásicos de lóbulos inferiores. No se observa derrame pleural.
Impresión: Examen sin evidencias de tromboembolismo pulmonar. Dilatación del sistema venoso ácigos y marcada circulación colateral venosa de la pared toracoabdominal.